INFORME DE TC DE TÓRAX

HALLAZGOS:
Vía aérea principal permeable. Engrosamiento bronquial leve. Algunas imágenes quísticas aéreas bilaterales, la de mayor tamaño en el lóbulo medio, mide 9 mm. Opacidades en vidrio esmerilado parcheadas basales bilaterales y engrosamiento septal, de predominio a izquierda. Bandas parenquimatosas basales izquierdas y en segmento anterior del LSD. No se identifican focos de condensación ni nódulos mayores de 5 mm. Superficies pleurales y pericardio sin alteraciones. Corazón de tamaño normal. Ateromatosis de vasos coronarios. Grandes vasos mediastínicos de calibre normal. Ateromatosis aórtica y de vasos supraaórticos. No se observan linfonodos mayores de 10 mm. No se identifican lesiones óseas traumáticas ni destructivas. Cambios degenerativos de la columna dorsolumbar.

IMPRESIÓN DIAGNÓSTICA:
Aumento atenuación en vidrio esmerilado y opacidades lineales en el lóbulo inferior izquierdo, un hallazgo específico, que podría ser de origen inflamatorio. Una enfermedad pulmonar intersticial relacionada a colagenopatía parece menos probable dada su asimetría. Ateromatosis aortocoronaria y de vasos supraaórticos. Se sugiere controlar.